DESCRIPCIÓN DE HALLAZGOS:
Se obtiene contraste adecuado de la arteria pulmonar y sus ramas. No se observa defecto de llene endoluminal sugerente de trombos. Lobectomía superior derecha. Reducción del derrame pleural encapsulado visible en tomografía previa del 28.05.2010. Ha aparecido un derrame pericardico de moderada cuantía. Linfonodos mediastínicos discretamente aumentado de tamaño, sin cambios significativos con respecto a tomografía previa. Linfonodos hiliares derechos discretamente aumentados de tamaño sin cambios. Cámaras cardíacas de tamaño normal.